TC de tórax

Hallazgos:
Árbol traqueo-bronquial principal permeable. Pulmones adecuadamente insuflados, sin imágenes de condensación. Nódulo pulmonar sólido en segmento superior del lóbulo inferior derecho de 6 mm, sin cambios. Otra imagen nodular subpleural basal anterior en el lóbulo inferior derecho de morfología triangular, posiblemente corresponda a linfonodo. Superficies pleurales y pericardio sin alteraciones. Corazón de tamaño normal. Grandes vasos mediastínicos de trayecto y calibre normales. No se observa linfonodos mediastínicos aumentados de tamaño. Espondilosis dorsal, resto del esqueleto torácico sin lesiones. Nódulo sólido en región mamaria izquierda de 9 mm.

Impresión diagnóstica:
Nódulo pulmonar del lóbulo inferior derecho, de naturaleza indeterminada, sin cambios. Nódulo mamario izquierdo.